Informe de TC de tórax
Hallazgos: Tráquea y bronquios principales permeables. En el parénquima pulmonar persiste extenso enfisema de distribución centro acinar, mayor hacia los lóbulos superiores. Persiste también algunas áreas de fibrosis cortical que se distribuyen preferentemente en los lóbulos inferiores. No observo focos de condensación, ni nodulos. Atelectasia pasiva basal posterior bilateral. Leve derrame pleural bilateral. A izquierda hay mínima cantidad de derrame, sin realce significativo de las hojas pleurales. Aorta y arteria pulmonar de calibre normal, múltiples placas ateromatosas que no estenosan el lumen a nivel de la aorta descendente. Corazón de tamaño normal. No hay alteraciones pericárdicas. No observo adenopatías mediastínicas.